Tomografía computada de tórax

Hallazgos:
En el territorio vascular pulmonar no se observan defectos de llene que sugieran tromboembolismo. El tronco de la arteria pulmonar principal mide 26 mm. Corazón aumentado de tamaño. La relación ventrículo derecho - ventrículo izquierdo es menor de 1. Eléctrodos marcapasos en extremo en ventrículo derecho. Linfonodos mediastínicos normales. Ateroesclerosis aórtica. Pulmones hipo insuflados. Engrosamiento bronquial bilateral. Leve derrame pleural derecho, asociado a atelectasia pasiva en el lóbulo inferior. Focos de condensación periférico en el segmento posterior y lateral del lóbulo inferior izquierdo.

Impresión diagnóstica:
No se observan signos de tromboembolismo. Condensación en el lóbulo inferior izquierdo. Leve derrame pleural derecho. Cardiomegalia. Ateroesclerosis aórtica.